Informe de TC de tórax
Hallazgos: Examen técnicamente adecuado, con buena opacificación de la arteria pulmonar y sus ramas. No se observan defectos de llene en el árbol arterial pulmonar compatibles con trombos. Tronco de la arteria pulmonar de 28 mm de diámetro. Cámaras cardiacas de tamaño conservado, con relación VD/VI < 1. Pericardio sin alteraciones. Grandes vasos mediastínicos sin alteraciones. Árbol traqueo-bronquial principal permeable. Foco de condensación basal posterior y lateral derecho, asociado a atelectasias subsegmentarias y áreas de atenuación en vidrio esmerilado. No observo nódulos sospechosos. Derrame pleural derecho laminar. No se observan linfonodos mediastínicos aumentados de tamaño. Esqueleto torácico sin lesiones traumáticas ni destructivas.
Impresión diagnóstica: Examen sin evidencias de tromboembolismo pulmonar. Foco de condensación basal derecho, compatible con el antecedente de neumonía.